Informe de TC de tórax

Descripción de hallazgos:
Tráquea y bronquios principales permeables. Pulmones adecuadamente insuflados, sin focos de condensación. Nódulos pulmonares menores a 4 mm, en lóbulo superior izquierdo (imagen 110, imagen 113), lóbulo medio (imagen 186, imagen 206) y lóbulo inferior izquierdo (imagen 236). Pleuras y pericardio sin alteraciones. Corazón de tamaño normal. Grandes vasos mediastínicos de calibre y trayecto normales. Como variante anatómica se identifica origen común del tronco braquiocefálico y la arteria carótida común izquierda. Linfonodos mediastínicos e hiliares de tamaño normal. Fracturas no desplazadas, de rasgo oblicuo, de los arcos posteriores de las costillas derechas, desde la primera a la séptima costilla.

Impresión:
Pequeños nódulos pulmonares bilaterales, de naturaleza indeterminada. Fracturas costales múltiples de arcos posteriores a derecha. No se observa neumotórax.